Hallazgos:
Examen técnicamente adecuado, con buena opacificación de la arteria pulmonar y sus ramas. No se observan defectos de llene en el árbol arterial pulmonar compatibles con trombos. Tronco de la arteria pulmonar de 23 mm de diámetro. Cámaras cardiacas de tamaño conservado, con relación VD/VI < 1. Grandes vasos mediastínicos sin alteraciones. No se observan linfonodos mediastínicos aumentados de tamaño. No se identifica derrame pleural ni pericárdico. Árbol traqueo-bronquial principal permeable. No se observan imágenes de condensación. Opacidades lineales en el vértice pulmonar derecho impresionan de origen cicatricial-secuelar. . Nódulos pulmonares en lóbulos inferior y superior derechos, de 12 y 6 mm respectivamente (imagen 113 y 214). Cambio degenerativo de la columna dorsal.

Impresión:
Examen sin evidencias de tromboembolismo pulmonar. Nódulos pulmonares derechos, inespecíficos.